Tomografía computada de tórax
Hallazgos: Vía aérea central permeable. Cisura accesoria medial del LID como variante. Atelectasias subsegmentarias bibasales, y tenue retículo y vidrio esmerilado en el aspecto posterior de ambos campos pulmonares de aspecto hipoventilatorio. Banda parenquimatosa apical derecha. No se observa nódulos sospechosos. Derrame pleural laminar derecho y leve izquierdo. Corazón de tamaño normal. Pericardio fino. Grandes vasos mediastínicos de trayecto y calibre normal. Ateromatosis aórtica y de troncos supraaórticos. Conglomerado de vasos tortuosos adyacentes al esófago distal. Dos adenopatías paratraqueales superiores izquierda de hasta 11 mm, y una en cadena mamaria derecha de 7 mm. No se observa lesiones óseas de aspecto agresivo.
Impresión diagnóstica: Adenopatías paratraqueales superiores y una en cadena mamaria derecha. Leve derrame pleural izquierdo y laminar derecho. Várices periesofágicas. Ateromatosis aórtica y supraaórtica.